TC DE TÓRAX
HALLAZGOS: Tráquea y bronquios permeables. No se observa imágenes de condensación. Han aparecido nuevos nódulos pulmonares, el de mayor tamaño en la língula mide 29 mm, el cual es comprime las estructuras broncovasculares adyacentes y determina atelectasia parcial del parénquima distal. También se observa importante aumento de tamaño de los nódulos bilaterales presentes en estudio previo, el de mayor tamaño paracisural derecho de 18 mm (imagen 129) (previo 3 mm). No se identifica derrame pleural. Corazón de tamaño conservado. Pericardio sin alteraciones. Grandes vasos mediastínicos de calibre y trayecto normal. Han aparecido adenopatías hiliar derecha de 12 mm y paraesofágica derecha de 11mm. No se observa lesiones óseas traumáticas ni destructivas. Reservorio de quimioterapia en región pectoral derecha con extremo distal en aurícula derecha.
IMPRESIÓN: Nódulos pulmonares bilaterales de mayor número y tamaño, compatibles con implantes secundarios. Adenopatías hiliar derecha y paraesofágica derecha, no evidentes en examen previo.